TOMOGRAFÍA COMPUTADA DE TÓRAX
DESCRIPCIÓN DE HALLAZGOS: Árbol traqueo-bronquial principal permeable. Ha disminuido los signos de edema pulmonar. Persisten algunas opacidades en vidrio esmerilado hacia los lóbulos inferiores y septos engrosados en la base izquierda.. Actualmente no son visibles los nódulos pulmonares descritos en estudio previo. No se observa focos de condensación. Atelectasias subsegmentarias en el lóbulo medio y língula. Leve derrame pleural bilateral, de menor cuantía que en estudio previo. No se observa derrame pericárdico. Corazón de tamaño normal. Calcificación de arterias coronarias. Ateromatosis aórtica y de vasos supraaórticos. Adenopatías mediastínicas bilaterales de hasta 12 mm. de leve menor tamaño y mejor definidas que en el estudio anterior. Adenopatías hiliares derechas de hasta 10 mm. Linfonodo paracardíaco derecho de 7 mm. Su número es algo mayor que lo esperado para ser sólo reactivos al edema. Linfonodos cervicales inferiores prominentes. Esqueleto torácico sin lesiones traumáticas ni infiltrativas evidentes.
IMPRESIÓN DIAGNÓSTICA: Disminución de los signos de edema pulmonar. Actualmente se han resuelto los nódulos pulmonares descritos en estudio previo, y con mayor probabilidad son nódulos relacionados con el edema. Leve derrame pleural bilateral, de menor cuantía. Adenopatías mediastínicas e hiliares derechas, de leve menor tamaño.